Informe de TC de tórax
Descripción de hallazgos: Árbol tráqueo-bronquial principal permeable. Pulmones bien insuflados, sin sombras de condensación ni enfisema. Nódulo adyacente a la cisura menor, a la cisura mayor derecha, en el segmento anterior del lóbulo inferior derecho sin cambios respecto a examen previo y en el lóbulo inferior izquierdo. Disminución de tamaño de nódulo de segmento basal lateral de lóbulo inferior derecho, actualmente de 2 mm. Bandas lineales de aspecto residual en el lóbulo inferior izquierdo, en el lóbulo medio y en segmento anterior del lóbulo superior derecho. No se observa derrame pleural. Grandes vasos de configuración y calibre conservado. Ateromatosis aórtica. Corazón de tamaño normal. No se observa linfonodos hiliares o mediastínicos aumentados de tamaño. Glándula tiroides aumentada de tamaño, especialmente en el lóbulo izquierdo, extendiéndose hacia la región superior del tórax.
Impresión: Control de pequeños nódulos pulmonares , observándose disminución del tamaño en uno de ellos y estabilidad de los restantes Ateromatosis aórtica. Bocio.